Informe de TC de tórax
Descripción de hallazgos: Se logra adecuada opacificación de la arteria pulmonar, sus ramas pricipales, lobares y segmentarias no logrando identificar defecto de llene sugerente de trombo. Aorta y troncos supraaortico visibles de calibre y trayecto conservado. Arteria pulmonar 24 mm Árbol tráqueo-bronquial principal permeable. Atelectasia completa del lobulo inferior izquierdo y parcial del lobulo inferior derecho. Derrame pleural bilateral. No se observa linfonodos mediastínicos aumentados de tamaño. Camaras cardiacas de tamaño normal. Enfisema subcutáneo de pared toráxica izquierda. Escaso neumomediastino. No se observa derrame pericardico
Impresión diagnóstica: Examen sin hallazgos sugerentes de TEP. Neumomediastino. Derrame pleural bilateral. Cardiomegalia global.